Informe de TC de tórax
Hallazgos: Árbol tráqueo-bronquial principal permeable. Grandes vasos mediastínicos sin hallazgos patológicos. Pulmones bien insuflados, sin sombras de condensación. Persisten nódulos de 3.5mm y 4 mm en lóbulo medio, de 4mm en segmento basal lateral de LID y de 4.5mm en el segmento basal anteromedial del LII, sin cambios respecto a examen previo. No se observa derrame pleural. No se observa linfonodos mediastínicos aumentados de tamaño. Corazón de tamaño normal. Catéter de quimioterapia en vena cava superior.
Impresión diagnóstica: Control pequeños nódulos pulmonares de naturaleza indeterminada, sin cambios respecto a examen previo.